Tomografía computada de tórax
Hallazgos: Nódulo de 6,5 mm de diámetro en el segmento anterior del lóbulo superior derecho. Nódulo periférico de 4 mm de diámetro en el segmento basal lateral del lóbulo inferior izquierdo. Nódulo calcificado de 2 mm de diámetro en el segmento posterior del lóbulo superior derecho. No se observan linfonodos mediastínicos aumentados de tamaño. Estructuras vasculares mediastínicas sin alteraciones. Cámaras cardiacas de tamaño normal. Arbol traqueobronquial principal permeable. No se observa lesiones en el esqueleto visible.
Impresión: Pequeños nódulos pulmonares en los segmentos mencionados de naturaleza indeterminada. Nódulo calcificado de aspecto benigno en el segmento posterior del lóbulo superior derecho.